Hallazgos: Aorta torácica con cambios ateroscleróticos, trayecto tortuoso y dilatación en su porción ascendente y descendente. Pequeña úlcera penetrante de aproximadamente de 8 mm en el inicio del arco aórtico. Divertículo aórtico del istmo, con base de 20 mm., y ulcera aórtica a la altura de D8, sin cambios significativos. Aneurisma fusiforme de aorta descendente, de hasta 46 mm, con trombosis parcial de leve mayor tamaño respecto a examen previo. El origen de la arteria carótida común izquierda se observa dilatado, mide de 19 mm, sin cambios. Las medidas de la aorta son: · Anillo valvular: 24 mm · Porción sinusal: 36 mm. · Unión sinotubular: 33 mm. · Aorta ascendente proximal: 42 mm. · Arco aórtico transverso: 31 mm. · Istmo aórtico: 32 mm. · Aorta descendente en el tercio medio: 46 mm. (trombosis parcial). · Aorta descendente distal: 26 mm. El tronco de la arteria pulmonar mide 27 mm. Corazón de tamaño normal. Pericardio sin lesiones. Arbol tráqueo bronquial principal permeable. Discreta morfología de la tráquea intratorácica en vaina de sable. Enfisema paraseptal de predominio en lóbulos superiores. Opacidades reticulares subpleurales bilaterales, de predominio en lóbulos inferiores, asociado a algunas bronquiolectasias por tracción. No se observa panalización. Nódulos pulmonares bilaterales, el mayor de 10 mm en el segmento basal lateral del lóbulo inferior izquierdo, subpleural, sin cambios respecto del estudio previo. Superficies pleurales sin alteraciones. Linfonodos mediastínicos e hiliares, algunos calcificados, sin cambios. Cambios degenerativos multisegmentarios en esqueleto torácico.
Impresión diagnóstica: Aneurisma fusiforme parcialmente trombosado en aorta descendente, de leve mayor calibre respecto al estudio previo. Dilatación de aorta ascendente. Pequeñas úlceras ateroscleróticas de la aorta. Enfisema asociado a opacidades en vidrio esmerilado con algunos elementos de fibrosis sin cambios significativos. Nódulos pulmonares sin variaciones.